Descripción de hallazgos:
Arbol tráqueo bronquial principal permeable. Nódulo sólido pulmonar, el lóbulo medio de 4 mm. y otro de 4 mm en el segmento basal anterior del LID. No se observan focos de condensación. Bandas atelectásicas basales bilaterales. No se observa derrame pleural. Grandes vasos mediastínicos de tamaño y calibre normal. Linfonodos mediastínicos de tamaño normal. Disminución de altura de cuerpos vertebrales dorsales inferiores. Estómago poco distendido de pared no evaluable. Se observa para-esofágico un linfonodo calcificado de 4 mm. Nódulos tiroídeos hipodensos, el de mayor tamaño a derecha. Esteatosis hepática.

Impresión diagnóstica:
Pequeños nódulos pulmonares de naturaleza indetermina. Finas bandas atelectásicas basales. Nódulos tiroídeos.